TC de tórax

Hallazgos:
Árbol tráqueo-bronquial principal permeable, con algunas secreciones en su lumen. Persiste lesión paramediastinica en el segmento basomedial del lóbulo inferior derecho, la cual ha disminuido significativamente de tamaño, de modo que actualmente mide 30 mm aproximadamente de diámetro mayor en el plano axial. Persisten múltiples atelectasias subsegmentarias de predominio en campo derecho. Ya no se observa derrame pleural a derecha. No hay adenopatías mediastinicas y un ganglio subcarinal que en examen previo midió 12 mm actuamente mide 8 mm. Nódulo en vidrio esmerilado puro del segmento apical del LSD, de 5 mm, estable. Resto del examen sin cambios significativos.

Impresión diagnóstica:
Significativa disminución de tamaño de lesión paramediastinica del LID, ganglio mediastínico y resolución de derrame derecho, elementos que sugieren etiología inflamatoria/infecciosa. Nódulo subsolido del LSD estable, se sugiere controlar.